Tomografía computada de tórax

Hallazgos:
Examen limitado por artefacto de movimiento respiratorio. Adecuado contraste de arteria pulmonar y ramas principales. No se observa efectos de llene sugerentes de trombos. Tronco de la arteria pulmonar de calibre normal, mide 24 mm. Cámaras cardíacas de tamaño conservado, con una relación VD-V I menor a 1. Calcificaciones en el plano valvular mitral. Aorta torácica de calibre conservado, con placas de ateroma parietales parcialmente calcificadas. Linfonodos mediastínicos de tamaño normal. Vía aérea principal permeable. No se observa focos de condensación ni nódulos pulmonares sospechosos. Atelectasias subsegmentarias basales derechas y en lóbulo medio. Derrame pleural laminar derecho. Severa incurvación escoliótica de columna dorsal de convexidad derecha.

Impresión:
Examen sin evidencias de tromboembolía pulmonar. Ateromatosis cálcica aórtica.